INFORME DE TC DE TÓRAX
HALLAZGOS: Leve engrosamiento bronquial bilateral. Bronquiectasias cilíndricas en ambos lóbulos superiores y en el lóbulo inferior derecho. Pequeños nódulos centrolobulillares en el LSD y en menor magnitud en el LSI por impactación mucosa de la vía aérea distal o bronquiolitis infecciosa subyacente. Atelectasia completa del lóbulo medio, con irregularidad de paredes bronquiales y dilatación. En ambos pulmonares se observan múltiples pequeños nódulos de 4 mm o menos. Superficies pleurales normales. La aorta ascendente mide 33 mm y la descendente 26. El tronco de la arteria pulmonar principal mide 27 mm. Corazón de tamaño normal. Placas de ateroma calcificadas en aorta y arterias coronarias. Pericardio normal. Linfonodos mediastínicos sin alteración. Incidentalmente se observan dos cálculos renales derechos de 5 mm.
IMPRESIÓN DIAGNÓSTICA: Bronquiectasias bilaterales. Impactación mucosa o bronquiolitis infecciosa en los lóbulos superiores Atelectasia cicatricial del lóbulo medio. Nódulos pulmonares bilaterales inespecíficos. Litiasis renal derecha.